TC de tórax
Descripción de hallazgos: Se obtiene contraste adecuado de arteria pulmonar hasta ramas segmentarias. Tronco de la arteria pulmonar de calibre normal. No se observa defectos de llene sugerentes de trombo. Aorta de trayecto y calibre normales. Corazón de tamaño normal. Relación VD/VI menor a 1. Pericardio fino. No se observa foco de condensación pulmonar u otras alteraciones de la atenuación del parénquima pulmonar. Tráquea y bronquios principales permeables.
Impresión diagnóstica: Sin evidencia de trombo embolía pulmonar.